Hallazgos: Se logra adecuado contraste a nivel de arteria pulmonar y ramas segmentarias. No se observan defectos de llene sugerentes de trombos. Arteria pulmonar a nivel de la bifurcación de calibre normal. Mide 26 mm. Corazón de tamaño aumentado, sin desviación de septo y con relación VD/VI menor a 1. Árbol tráqueo-bronquial principal permeable. Aorta elongada. Calcificaciones parietales a nivel aórtico y de arterias coronarias. Bronquio del lóbulo medio amputado, sin evidencias de masa, perdiéndose en una banda densa cisural con una calcificación central, que pudiera corresponder a una banda atelectásica, probablemente antigua. Mosaico de perfusión, con áreas de mayor transparencia, en las que disminuye la representación de estructuras vasculares asociado a algunas bronquiectasias por tracción, de predominio en segmentos basales de ambos lóbulos inferiores. No se observa derrame pleural. No se observa linfonodos mediastínicos aumentados de tamaño. Espondilosis dorsal.
Impresión diagnóstica: Examen sin hallazgos sugerentes de tromboembolismo pulmonar. Signos de bronquiolitis obliterante, de predominio en segmentos basales de ambos lóbulos inferiores. Amputación del bronquio del lóbulo medio asociado a banda atelectásica probablemente antigua. Cardiomegalia. Ateromatosis aórtica y de arterias coronarias.